Informe de TC de tórax

Descripción de hallazgos:
Traquea y bronquios principales permeables. Opacidades hipoventilatorias basales bilaterales. En el presente control ya no se visualizan nódulos pulmonares, tampoco observo otras opacidades sospechosas. Leve ateromatosis de la aorta torácica Arteria pulmonar de calibre normal. Corazón de tamaño conservado. No hay derrame pleural ni derrame pericárdico. Reservorio de quimioterapia en pared torácica superior izquierda, con extremo distal de catéter en vena cava superior.

Impresión:
Sin evidencia de diseminación torácica.